Tomografía computada de tórax

Hallazgos:
Árbol traqueo-bronquial principal permeable. Aéreas de retículo subpleural en ambos pulmones, asociado a tenue esmerilado y bronquiectasias y bronquielectasias por tracción, con gradiente craneocaudal, mayores en la base izquierda. No se identifica panalización como rasgo predominante. Nódulo sólido de 4 mm en segmento medial de lóbulo medio (imagen 182). Nódulo de 4 mm en segmento lateral de LM subpleural y de aspecto poligonal (imagen 176) que podría corresponder a linfonodo. No se observa derrame pleural ni pericárdico. Corazón de tamaño normal. Calcificación pericárdica derecha, inespecífica. Arteria pulmonar mide 29 mm. Carótida común izquierda presenta origen común con tronco arterial braquiocefálico derecho. Vasos supraaórticos de calibre normal. No se observa linfonodos mediastínicos aumentados de tamaño. Cambios degenerativos en columna torácica. No se observa lesiones traumáticas ni infiltrativas.

Impresión diagnóstica:
Signos de enfermedad intersticial difusa con fibrosis, con patrón de posible UIP. Pequeño nódulo pulmonar del lóbulo medio, inespecífico.